Informe de TC de tórax
Descripción de hallazgos: Tráquea y bronquios principales permeables. Estructuras vasculares mediastínicas de trayecto y calibre normales. Corazón de tamaño normal. Pericardio fino. Densidades centrolobulillares agrupadas en el segmento posterior de lóbulo superior derecho. Tenues sobre opacidades focales con lesión de esmerilado y densidad lineal aspecto residual en el lóbulo medio. Nódulo sólido de 4 mm en el lóbulo inferior izquierdo ( imagen 201). No se observa linfonodos mediastínicos aumentados de tamaño.
Impresión: Opacidades centrolobulillares agrupadas en el lóbulo superior derecho compatibles con bronquiolitis exudativa. Opacidades focales posiblemente residuales en el lóbulo medio. Nódulo sólido de naturaleza indeterminada en el lóbulo izquierdo.